Tomografía computada de tórax

Descripción de hallazgos:
Vía aérea central permeable. Atelectasia cicatricial completa del lóbulo superior derecho, y el lóbulo inferior izquierdo, que se mantienen respecto a tomografía previa. Las opacidades en árbol en brote de lóbulos de los vértices pulmonares han disminuido con respecto a tomografía previa, al igual que en el tamaño de nódulos en el segmento apical posterior del lóbulo superior izquierdo. No se observa nuevas opacidades pulmonares ni cavitaciones. La densidad del parénquima pulmonar es inhomogénea, lo que se exacerba francamente en la adquisición en espiración, indicando atrapamiento aéreo. Corazón y vasos mediastínicos desplazados a la izquierda, de calibre y configuración normal. No hay derrame pleural ni derrame pericárdico. No hay lesiones óseas destructivas.

Impresión:
Disminución de la opacidad en árbol en brote de los vértices pulmonares y del tamaño de los nódulos pulmonares, aunque existe significativas opacidades residuales por lo que no se puede descartar actividad de la enfermedad. Atelectasia cicatriciales del lóbulo superior derecho y lóbulo inferior izquierdo. Extensa bronquiolitis obliterativa.